Hallazgos: Árbol traqueo-bronquial principal permeable. Pulmones adecuadamente insuflados, sin imágenes de condensación ni nódulos sospechosos. Algunas finas bandas atelectásicas bilaterales. Nódulo calcificado apical derecho de 5 mm, benigno (imagen 77). No se observa derrame pleural ni pericárdico. Corazón de tamaño normal. Calcificaciones coronarias. Grandes vasos mediastínicos de trayecto y calibre normales. Escasas placas ateromatosas calcificadas aórticas. No se observan linfonodos mediastínicos ni axilares aumentados de tamaño. Esqueleto torácico sin lesiones traumáticas ni destructivas evidentes. Cambios degenerativos multisegmentarios. Bocio y nódulos tiroideos bilaterales con calcificaciones, sin cambios significativos.
Impresión: Examen sin evidencias de diseminación torácica de primario conocido. Ateromatosis aortocoronaria. Bocio multinodular, sin cambios.